TC DE TÓRAX

HALLAZGOS:
Artefacto de hipoinsuflación y movimiento respiratorio que limita parcialmente la evaluación. Tráquea y bronquios principales permeables. Divertículo traqueal izquierdo. Foco de relleno alveolar periférico en segmento apicoposterior de lóbulo superior izquierdo. No se observan nódulos pulmonares sospechosos mayores 6 mm. Leve a moderado derrame pleural derecho de densidad líquida, con imagen de condensación de aspecto atelectásico del lóbulo inferior derecho y bandas atelectásicas en lóbulo medio y superior derecho. Corazón aumentado de tamaño, con dilatación biauricular. No se observa derrame pericárdico. Grandes vasos mediastínicos de calibre conservados. El tronco la arteria pulmonar mide 28 mm. Finas calcificaciones parietales en el arco aórtico. No identifico adenopatías mediastínicas. Esqueleto torácico sin lesiones agresivas evidentes. Cambios degenerativos en columna dorsal. Calcificaciones tiroideas y nódulo hipodenso de 9 mm a derecha.

IMPRESIÓN:
Foco de relleno alveolar en lóbulo superior izquierdo, de posible origen inflamatorio infeccioso. Leve a moderado derrame pleural derecho, con atelectasia del lóbulo inferior. Ateromatosis aórtica. Cardiomegalia, con dilatación biauricular. Nódulo tiroideo derecho.